Informe de TC de tórax
Hallazgos: Vena subclavia y yugular interna derechas permeables al igual que en tronco venoso braquiocefálico derecho. A la izquierda se aprecia adecuada permeabilidad de la vena subclavia, la vena yugular interna es de pequeño calibre. El tronco venoso braquiocefálico izquierdo es permeable, de buen calibre. La vena ácigos es prominente. La vena cava superior presenta una estenosis filiforme, a partir del cayado de la ácigos hasta unión cavo atrial. El catéter venoso izquierdo presenta su extremo distal dirigido hacia el cayado de la vena ácigos. Atrio y ventrículo derechos de calibre normal. Abundantes colaterales venosas en la pared torácica y mediastino, hacia la vena ácigos - Vena cava inferior. Vena cava inferior permeable, sin áreas de estenosis. Vía aérea central permeable. Parénquima pulmonar poco insuflados, opacidades de aspecto atelectásico en ambas bases. Opacidad en vidrio esmerilado mal delimitada en segmento apicoposterior del lóbulo superior izquierdo. No hay derrame pleural ni pericárdico. Calcificación pericárdica leve.
Impresión diagnóstica: Estenosis filiforme de la vena cava superior. Múltiples colaterales venosas. Estenosis de la vena yugular interna izquierda. Foco de aspecto inflamatorio en el lóbulo superior izquierdo, atelectasias basales. Aislada calcificación pericárdica.